TC de tórax

Hallazgos:
Se ha retirado el tubo de drenaje pleural izquierdo. Ha aumentado el derrame. Con uso de contraste endovenoso la superficie pleural se observa engrosada, captante, sin evidentes imágenes nodulares. La lesión mediastínicas y adenopatías no presentan variaciones significativas. Corazón y grandes vasos sin cambios.

Impresión:
Aumento del derrame pleural al comparar con estudio anterior. Engrosamiento pleural izquierdo. La lesión mediastinica y adenopatías no presentan variaciones.